TC de tórax

Descripción de hallazgos:
Tronco de arteria pulmonar de calibre normal (20 mm). Ambas ramas principales permeables, la rama izquierda presenta material adosado a la pared y un defecto lineal no oclusivo. Estenosis focal y material lineal intraluminal en la rama lobar inferior derecha, asociado a representación discontinua - Oclusión de la ramas segmentarias posterior y lateral del lóbulo inferior derecho. Corazón de tamaño normal sin dilatación del VD. Aorta torácica de calibre conservado, no hay hipertrofia de arterias bronquiales. Árbol traqueobronquial principal permeable, parénquima pulmonar poco insuflado, extensas lesiones hipodensas periféricas bien delimitadas en el lóbulo inferior derecho, asociado a cicatrices lineales en el lóbulo medio y ambos lóbulos inferiores, que impresionan como secuelas de infartos pulmonares. No observo lesiones óseas.

Impresión:
Secuelas de tromboembolismo no reciente con material luminal en rama principal izquierda y ramas lobar y segmentarias para el lóbulo inferior derecho asociado a secuelas de infartos pulmonares en ambos lóbulos inferiores y lóbulo medio. No se observa tromboembolismo reciente.